TC de tórax

Hallazgos:
Aorta torácica de calibre y trayecto conservados en todos sus segmentos, con placas ateromatosas parcialmente calcificadas parietales. No se observa hematomas parietales ni flap de disección. Tronco de la arteria pulmonar de 28 mm de diámetro. Corazón levemente aumentado de tamaño. Calcificaciones en arterias coronarias y stent en arterias CD y DA. Linfonodos mediastínicos de tamaño normal. Superficies pleurales y pericardio sin alteraciones. Árbol traqueo-bronquial principal permeable. Atelectasias subsegmentarias basales posteriores. No se identifica imágenes de condensación ni nódulos sospechosos. Pequeños nódulos tiroideos bilaterales de hasta 8 mm. Nódulo sólido mamario izquierdo de 15 mm. Esqueleto torácico sin lesiones infiltrativas. Vesícula biliar parcialmente distendida, sin embargo, presenta leve a moderado edema de la pared y cálculos calcificados en el lumen, varios de ellos ubicados en el conducto cístico. El colédoco mide hasta 10 mm, afinándose hacia distal.

Impresión:
Examen sin evidencia de síndrome aórtico agudo. Colelitiasis y edema de la pared vesicular, que puede estar en contexto de colecistitis aguda en evolución. Ateromatosis aórtica y coronaria. Pequeños nódulos tiroideos. Nódulo mamario izquierdo.